Tomografía computada de tórax

Descripción de hallazgos:
Árbol traqueo-bronquial principal permeable. Pulmones sin imágenes de condensación. En el segmento anterior del LSD, se observa quiste pulmonar de 10 mm, inespecífico. Algunos nódulos pulmonares bilaterales, de hasta 4 mm. Pequeñas bandas atelectásicas subsegmentarias bibasales. Superficies pleurales y pericardio sin alteraciones. Corazón de tamaño normal. Grandes vasos mediastínicos de trayecto y calibre normales. No se observan linfonodos mediastínicos aumentados de tamaño. Esqueleto torácico sin lesiones destructivas. Lesiones focales hepáticas y renales hipodensas, ya descritas en TC reciente del 08 de enero de 2015.

Impresión:
Pequeños nódulos pulmonares bilaterales, de naturaleza indeterminada.